Tomografía computada de tórax

Hallazgos:
Árbol traqueobronquial principal permeable. Leve engrosamiento bronquial bilateral, con algunas impactaciones mucosas. No se observan focos de condensación ni nódulos pulmonares sospechosos. Atelectasias subsegmentaria basal derecha. Foco de condensación - atelectasia basal izquierda. Algunos pequeños nódulos centrolobulillares del LSI. Corazón de tamaño aumentado. Placas de ateroma calcificadas marginales aorto-coronarias y de vasos supraaórticos. Grandes vasos mediastínicos de calibre y trayecto conservados. No se identifican linfonodos mediastínicos aumentados de tamaño. Superficie pleural y pericardio sin alteraciones. Secuela de fracturas costales bilaterales.

Impresión diagnóstica:
Foco de condensación-atelectasia de lóbulo inferior izquierdo asociado a nódulos centrolobulillares del lóbulo superior izquierdo y engrosamiento bronquial bilateral que pueden estar en contexto inflamatorio - Infeccioso. Leve cardiomegalia. Ateromatosis aortocoronaria y de vasos supraaórticos. Fracturas costales antiguas bilaterales.